TC de tórax

Hallazgos:
Árbol traqueo-bronquial principal permeable. Leve engrosamiento bronquial difuso. Pulmones con opacidades en vidrio esmerilado, difusas, bilaterales y de predominio periférico y en los lóbulos inferiores. Asociada a leve engrosamiento de septos interlobulillares y atelectasias lineales en los lóbulos inferiores. No se identifican nódulos pulmonares mayores de 5 mm de diámetro. No se identifica derrame pleural. Pericardio sin alteraciones. Corazón de tamaño normal. Grandes vasos mediastínicos de trayecto y calibre normales. Tronco arteria pulmonar de 26 mm de diámetro. Leve ateromatosis calcificada aórtica. Linfonodos mediastínicos prominentes. Esqueleto torácico sin lesiones.

Impresión diagnóstica:
Compromiso parenquimatoso pulmonar bilateral multifocal altamente sugerente de corresponder a neumopatía CoVID 19. Leve ateromatosis calcificada aórtica.